Informe de TC de tórax

Hallazgos:
Vía aérea principal permeable. Pulmones sin imágenes de condensación. Nódulo pulmonar subpleural de 4 mm en el segmento medial de LM (imagen 159). Foco de enfisema centrolobulillar en el LSI. Corazón de tamaño normal. Grandes vasos mediastínicos de calibre y trayecto conservado. Pleura y pericardio sin alteraciones. No se identifica linfonodos mediastínicos aumentados de tamaño. Esqueleto torácico sin lesiones traumáticas ni destructivas. Foco de enostosis en el arco posterior de la séptima costilla derecha. Reservorio de quimioterapia sobre el músculo pectoral derecho, con extremo distal del catéter en aurícula derecha.

Impresión:
Nódulo pulmonar, estable.